Informe de TC de tórax

Hallazgos:
Árbol tráqueo-bronquial principal permeable. Grandes vasos mediastínicos de trayecto y calibre normal. Derrame pleural moderado bilateral, mayor a izquierda asociado a atelectasia pasiva de segmentos dependientes. No se observa linfonodos mediastínicos aumentados de tamaño. Corazón de tamaño normal. Vía venosa en vena cava superior.

Impresión:
Derrame pleural moderado bilateral. Condensación - atelectasia de segmentos basales.